Descripción de hallazgos: Tráquea y bronquios permeables y de calibre normal. Enfisema pulmonar de predominio centrolobulillar y paraseptal, con mayor compromiso en los lóbulos superiores. Pequeños nodulos pulmonares calcificados bilaterales de aspecto benigno. Nódulo pulmonar no calcificado de 3 mm en el segmento ápico-posterior del lóbulo superior izquierdo, sin variaciones. En el vértice de este segmento se observa otros dos pequeños nódulos de 3 mm, sin cambios con respecto a examen previo. Nodulo de 3 mm en el segmento basal posterior del lobulo inferior derecho, sin cambios. No se observan focos de condensación. Superficies pleurales normales. Grandes vasos de configuración y calibre conservado. Ateromatosis aórtica y de arterias coronarias. Corazón de tamaño normal. Calcificaciones en el plano de la válvula aórtica. No se observan linfonodos hiliares o mediastínicos aumentados de tamaño.
Impresión: Enfisema pulmonar. Pequeños nódulos pulmonares de naturaleza indeterminada, estables en tamaño. Ateromatosis aórtica y de arterias coronarias. Calcificaciones en el plano de la válvula aortica.